TC de tórax

Descripción de hallazgos:
Árbol traqueo-bronquial principal permeable, con leve dilatación bronquiolar en segmento apicoposterior del lóbulo superior izquierdo y lóbulo medio e impactaciones mucosas en dichos segmentos y en los segmentos apical y posterior del lóbulo superior derecho. Además hay algunos micronódulos subsólidos mal definidos en la regiones apicales de ambos pulmones, de distribución centrolobulillar. No se observan imágenes de condensación ni nódulos mayores de 5 mm. Mínimo enfisema pulmonar Superficies pleurales y pericardio sin alteraciones. Corazón de tamaño normal. Grandes vasos mediastínicos de trayecto y calibre normales. Ateromatosis del arco aórtico, aorta descendente y vasos supraaórticos. No se observa linfonodos mediastínicos aumentados de tamaño. Esqueleto torácico sin lesiones traumáticas ni infiltrativas evidentes.

Impresión diagnóstica:
Examen sin signos de diseminación torácica. Bronquiolectasias bilaterales y algunos signos inflamatorios de la vía aérea distal. Ateromatosis aórtica. Mínimo enfisema pulmonar.